TOMOGRAFÍA COMPUTADA DE TÓRAX

HALLAZGOS:
Se obtiene contraste adecuado de la arteria pulmonar y sus ramas. No se observa defectos de llene sugerentes de trombo hasta ramas segmentarias. Tronco de la arteria pulmonar de calibre normal. Camaras cardiacas de tamaño dentro de rangos normales. Relacion VD/VI menor a 1. Foco de condensación en segmentos basales del lóbulo inferior izquierdo, con algunas imágenes hipodensas en su espesor., Neumomediastino y enfisema en el intersticio pulmonar peribroncovascular y periférico (subpleural). Tubo endotraqueal con su extremo distal a 4 cm de la carina Sonda enteral avanzada hasta abdomen. Linea venosa en vena cava superior.